TC DE TÓRAX
ANTECEDENTES: Sospecha neumonía, cirrosis hepática.
HALLAZGOS: Vía aérea central permeable. Engrosamiento difuso de las paredes bronquiales. No se observa focos de condensación. No se identifica nódulos pulmonares sospechosos. No se observa derrame pleural significativo. Grandes vasos mediastínicos de calibre normal. Calcificaciones aórticas y en troncos supraaórticos. Corazón de tamaño conservado. No se observa derrame pericárdico. Calcificaciones coronarias. Linfonodos mediastínicos de hasta 10 mm. Pequeña hernia hiatal por deslizamiento. Esqueleto sin lesiones destructivas.
IMPRESIÓN DIAGNÓSTICA: Ateromatosis aortocoronaria. Pequeña hernia hiatal.